INFORME DE TC DE TÓRAX

HALLAZGOS:
Examen técnicamente adecuado, con buena opacificación de la arteria pulmonar y sus ramas. Se observan defectos de llene en la arteria para el segmento posterior del lóbulo superior derecho y en la arteria para el lóbulo inferior derecho. Tronco de la arteria pulmonar de 22 mm de diámetro. Relación VD/VI < 1. Grandes vasos mediastínicos sin alteraciones. No se observan linfonodos mediastínicos aumentados de tamaño. Corazón de tamaño normal. Superficies pleurales y pericardio sin alteraciones. Árbol traqueo-bronquial principal permeable. Nódulo sólido de 4 mm en el segmento superior del lóbulo inferior derecho, nódulo de 4 mm en el segmento apical del lóbulo superior derecho, nódulo de 3 mm en el segmento anteromedial del lóbulo inferior izquierdo, nódulo subpleural de 4 mm en el segmento lateral del lóbulo inferior izquierdo. Esqueleto torácico sin lesiones. Hernia hiatal por deslizamiento

IMPRESIÓN:
Hallazgos compatibles con tromboembolismo pulmonar derecho en ramas segmentarias. Nódulos pulmonares de naturaleza indeterminada. Hernia hiatal por deslizamiento.